Tomografía computada de tórax
Descripción de hallazgos: Tráquea y bronquios principales permeables. Estructuras vasculares mediastínicas de trayecto y calibre normales. No se observan nódulos pulmonares sospechosos. Tenues densidades centrolobulillares bilaterales en los lóbulos superiores normalmente. En mediastino se identifica un linfonodo aortopulmonar discretamente aumentada tamaño (11 mm en el eje menor). Corazón de tamaño normal. Pericardio fino. Nuevo Superficie pleural lisa.
Impresión diagnóstica: Sin lesiones pulmonares sospechosos. Densidades centrolobulillares posiblemente en relación a bronquiolitis respiratoria asociada a hábito tabáquico. Discreto aumento de tamaño de linfonodo mediastínico aortopulmonar.